Tomografía computada de tórax
Hallazgos: Árbol traqueo-bronquial principal permeable. No se observan focos de condensación ni nódulos sospechosos. Superficies pleurales y pericardio sin alteraciones. Corazón de tamaño normal. Grandes vasos mediastínicos de trayecto y calibre normales. No se observan linfonodos mediastínicos aumentados de tamaño. Espondilosis dorsal, sin lesiones destructivas.
Impresión diagnóstica: Examen sin hallazgos sugerentes de diseminación en el tórax.